Descripción de hallazgos: Árbol tráqueo bronquial principal permeable. Pulmones bien insuflados. No se observa focos de consolidación. Bandas atelectásicas de língula y lóbulos inferiores. Nódulos de 2 mm en el segmento lateral del lóbulo medio (paracisural) y en segmento lingular inferior. Leve engrosamiento pleural basal bilateral. Grandes vasos mediastínicos de trayecto y calibre normales. Corazón de tamaño normal. Ateromatosis cálcica de arterias coronarias. No se identifica linfonodos mediastínicos aumentados de tamaño. En el arco anterior de la quinta costilla derecha se observa discreta angulación e interrupcion de la cortical sospechosa de fractura.
Impresión: Atelectasias lineales en língula y lóbulos inferiores. Nódulos pulmonares de naturaleza indeterminada. Leve engrosamiento pleural bilateral. Probable fractura costal.